Hallazgos:
Árbol traqueo-bronquial principal permeable. Pulmones sin imágenes de condensación ni nódulos sospechosos. Pequeños nódulos calcificados bilaterales, benignos. Superficies pleurales y pericardio sin alteraciones. Corazón de tamaño normal. Calcificaciones en arterias coronarias. Grandes vasos mediastínicos de trayecto y calibre normales. Repermeabilización del árbol vascular arterial pulmonar, persistiendo trombos residuales lineales en las ramas para los lóbulos inferiores. Ateromatosis aortica y de vasos supra-aórticos. Leve dilatación de arterias bronquiales desde la aorta descendente proximal, no superan los 3 mm. No se observan linfonodos mediastínicos aumentados de tamaño. Esqueleto torácico sin lesiones traumáticas ni destructivas. Catéter con reservorio con extremo distal en unión cavo atrial. Cambios cicatriciales en las partes blandas de la pared torácica anterior derecha.

Impresión diagnóstica:
Examen sin evidencia de diseminación torácica. Resolución casi completa del TEP conocido. Ateromatosis aortica, coronaria y de vasos supraaorticos.